Informe de TC de tórax

Hallazgos:
Árbol tráqueo-bronquial principal permeable. Grandes vasos mediastínicos de trayecto y calibre normal. Pulmones bien insuflados, sin imágenes de condensación ni nódulos. Atelectasias subsegmentarias de la língula. No se observa derrame pleural. No se observa linfonodos mediastínicos aumentados de tamaño. Corazón aumentado de tamaño. Cambios postquirúrgico de esternotomía con alambres de cerclaje indemnes y aumento de atenuación del tejido adiposo. No se observan colecciones. Clips quirúrgicos en mediastino.

Impresión:
Atelectasia subsegmentaria de la língula. Cambios postquirúrgicos recientes.